Tomografía computada de tórax
Descripción de hallazgos: Tráquea y bronquios permeables y de calibre normal. En el parénquima se observan algunas bandas lineales que pueden corresponder a atelectasia subsegmentaria o cicatriciales. No se observan focos de condensación. Leve a moderado derrame pleural derecho. Corazón levemente aumentado de tamaño. Discreto engrosamiento pericárdico. Elementos de sutura en la pared aórtica. No se observa linfonodos hiliares o mediastínicos aumentados de tamaño.
Impresión diagnóstica: Derrame pleural derecho. Corazón levemente aumentado de tamaño.